Informe de TC de tórax

Descripción de hallazgos:
Atelectasia cicatricial del lóbulo medio. En la língula persisten dos pequeñas opacidades nodulares de 3 y 4 mm descrita en examen del año 2007. No se observan otros nódulos. Bandas lineales de aspecto atelectásico basal bilateral. Ateromatosis aórtica y de arterias coronarias. Corazón de tamaño normal. No se observan linfonodos hiliares o mediastínicos aumentados de tamaño. Glándula tiroides aumentada de tamaño, destacando un nódulo de 2,6 cm en el istmo.

Impresión diagnóstica:
Pequeños nódulos en la língula están presentes desde el año 2007. Atelectasia cicatricial del lóbulo medio. Nódulos tiroideos. Ateromatosis aórtica y de arterias coronarias.